Hallazgos: Tráquea y bronquios permeables, de calibre conservado. Parénquima pulmonar sin focos de condensación ni nódulos sospechosos. Pequeño quiste del espacio aéreo en el lóbulo superior izquierdo de 9 mm. No se observa derrame pleural. Grandes vasos del mediastino de trayecto y calibre conservado. Vía venosa con extremo en vena cava superior. No se observan signos de trombosis. Corazón de tamaño normal. Linfonodos hiliares y mediastínicos sin alteraciones. No se identifican lesiones óseas.
Impresión diagnóstica: Examen sin hallazgos de significativos.